TC de tórax

Hallazgos:
Examen técnicamente adecuado, con buena opacificación de la arteria pulmonar y sus ramas. No se observan defectos de llene en el árbol arterial pulmonar compatibles con trombos. Tronco de la arteria pulmonar de23 mm de diámetro. Cámaras cardiacas de tamaño conservado, con relación VD/VI < 1. No se observa derrame pericárdico. Aorta permeable, de calibre normal. No se observan linfonodos mediastínicos ni hiliares aumentados de tamaño. Leve derrame pleural izquierdo. Árbol traqueo-bronquial principal permeable. Pulmones con bandas atelectásicas bibasales. No se observa foco de condensación. Neumoperitoneo y enfisema en la pared abdominal anterior. Se visualiza parcialemente una colección retroperitoneal izquierda de 4 cm aproximados de diámetro transverso, sugerente de hematoma de aspecto subagudo. Esqueleto torácico sin lesiones.

Impresión:
Examen sin evidencias de tromboembolismo pulmonar. Leve derrame pleural izquierdo. Neumoperitoneo y enfisema de la pared abdominal anterior. Colección retroperitoneal izquierda que impresiona corresponder a un hematoma en etapa subaguda.